TC DE TÓRAX

HALLAZGOS:
Traquea aumentada de calibre hasta 38 mm. Se observa divertículo traqueal en el tercio medio. Presenta multiples bronquiectasias cilindricas, varicosas y quísticas de predominio central, con paredes engrosadas. Que han aumentado de tamaño respecto a estudio previo. En el parénquima pulmonar se observa en forma difusa opacidades nodulares con morfología de árbol en brote, moderado engrosamiento bronquial y bronquiolar y algunas opacidades en vidrio esmerilado. Condensaciones peribronquiales y periféricas, más destacadas en el segmento apical del lóbulo superior derecho y segmentos posteriores de los lóbulos inferiores. Bulas apicales izquierdas, la mayor de 58 x 35 mm. Grandes vasos mediastínicos de trayecto y calibre normal. No se observa derrame pleural. Adenopatías mediastínicos paratraqueales de hasta 16mm. Corazón de tamaño normal.

IMPRESIÓN:
Traqueobronquiomegalia compatible con Síndrome de Mounier Kuhn. Signos de bronquiolitis infecciosa extensa bilateral y pequeños focos de condensación bilateral. Bula apical izquierda.